TC DE TÓRAX

HALLAZGOS:
Árbol tráqueo-bronquial principal permeable. Grandes vasos mediastínicos de trayecto y calibre normal. Pequeño nodulo pulmonar de 3 mm de diámetro en el lobulo medio, sin variaciones. No se observa derrame pleural. No se observa linfonodos mediastínicos aumentados de tamaño. Corazón de tamaño normal. Cateter de quimioterapia con su extremo distal en aurícula derecha.

IMPRESIÓN:
Nodulo pulmonar estable en tamaño.